Descripción de hallazgos: Examen limitado por artefacto de movimiento. No se observan defectos categóricos de llene en el árbol arterial pulmonar compatibles con trombos, en las condiciones del estudio descritas. Tronco de la arteria pulmonar de 31 mm de diámetro. Cámaras cardiacas aumentadas de tamaño. Grandes vasos mediastínicos de calibre y trayecto conservado. Placas ateromatosas calcificadas en la aorta y en arterias coronarias. No se observan linfonodos mediastínicos aumentados de tamaño. Árbol traqueo-bronquial principal permeable. Pulmones adecuadamente insuflados, sin imágenes de condensación. Derrame pleural izquierdo laminar. Imagen nodular calcificada en el segmento posterior del lóbulo inferior derecho de 20 mm de diámetro mayor, inespecífica. Catéter venoso central con extremo distal proyectado a la vena cava inferior.
Impresión: Examen sin evidencias de tromboembolismo pulmonar. Aumento del calibre del tronco de la arteria pulmonar que puede estar en el contexto de hipertensión pulmonar. Cardiomegalia global. Ateromatosis cálcica aortocoronaria. Derrame pleural izquierdo laminar. Imagen nodular calcificada en el lóbulo inferior derecho, inespecífica.